HALLAZGOS:
Artefactos de movimiento que degradan la calidad de la imagen. Árbol traqueo-bronquial principal permeable. Pulmones adecuadamente insuflados. Tenues opacidades centrolobulillares en el LM y el segmento lingular del LSI. Nódulo calcificado de 7 mm en el segmento basal anterior de LID y otro de 4 mm en el segmento apicoposterior del LSI. Enfiema centrolobulillar y paraseptal en ambos lóbulos superiores. Superficies pleurales sin alteraciones. Corazón de tamaño normal. Pericardio sin alteraciones. Grandes vasos mediastínicos de trayecto y calibre normales. No se observan linfonodos mediastínicos aumentados de tamaño. Linfonodos calcificados paratraqueal inferior derecho e hiliares bilaterales. Cambios degenerativos en la columna dorsal.

IMPRESIÓN DIAGNÓSTICA:
Tenues opacidades centrolobulillares en el LM y el segmento lingular del LSI, que podría corresponde a patología de la vía aérea pequeña de probable origen infeccioso. Enfiema centrolobulillar y paraseptal en ambos lóbulos superiores. Linfonodos calcificados paratraqueal inferior derecho e hiliares bilaterales.